TC de tórax
Hallazgos: Árbol tráqueo-bronquial principal permeable. Grandes vasos mediastínicos de trayecto y calibre normal. Pulmones bien insuflados. En el segmento lingular inferior se observa opacidad focal parcialmente nodular de 22 mm de bordes bien definidos que contacta la pleura, sin calcificaciones . Realza más de 10 UH con administración de contraste. Opacidad nodular en vidrio esmerilado de 4 mm en el segmento lateral del LID. Algunos nódulos pulmonares sugerentes de linfonodos adosados a las cisuras. Leve engrosamiento pleural basal izquierdo con bandas parenquimatosas y densidades lineales irregulares adyacentes. Derrame pleural laminar izquierdo. Linfonodos mediastínicos paratraqueales izquierdos aumentados de tamaño, algunos linfonodos calcificados. Corazón de tamaño normal. Cambios degenerativos de columna dorsal. Aorta con calcificaciones parietales.
Impresión diagnóstica: Opacidad focal lingular. En el diagnóstico diferencial considerar lesión inflamatoria vs neoplasia. Se sugiere controlar. Ligero engrosamiento pleural izquierdo de aspecto inespecífico. Leve derrame pleural bilateral. Adenopatías paratraqueales izquierdas. Ateromatosis aórtica.